TC de tórax
Descripción de hallazgos: Árbol tráqueo-bronquial principal permeable. Múltiples nódulos pulmonares ya descritos en examen previo, los mayores ubicados en segmentos apical del lóbulo superior derecho de 14 mm y en segmento basal lateral de 16 mm, los que impresionan haber dismiuido en el rango de 2 mm con respecto a examen anterior. Destaca cavitación de nódulo de 10 mm en segmento basal lateral derecho. No se observa derrame pleural ni neumotórax. Grandes vasos mediastínicos de trayecto y calibre normal. Placas hipodensas ulceradas en aorta descendente. Placas de ateroma calcificadas en arco aórtico asociado a placas hipodensas irregulares en aorta descendente. No se observa linfonodos mediastínicos aumentados de tamaño. Algunos de ellos calcificados. Corazón de tamaño normal. Glándula tiroides con pequeñas lesiones nodulares hipodensas. Reservorio y catéter de quimioterapia subclavio izquierdo con su extremo distal en tronco braquiocefálico izquierdo.
Impresión: Control de nódulos pulmonares con leve disminución de tamaño con respecto a examen previo. Ateromatosis mixta aórtica.